TC de tórax
Hallazgos: Vía aérea central permeable. Pulmones adecuadamente insuflados, no se demostró nódulos pulmonares. Focos mal delimitados de aumento de la densidad en vidrio esmerilado la periferia del lóbulo medio, tenue patrón de atenuación pulmonar en mosaico hacia lóbulos inferiores que posiblemente refleja alteración de la vía aérea de tipo inflamatorio. No observo adenopatías mediastínicas. Ateroma cálcico del arco aórtico, troncos supraaórticos con moderada estenosis de arteria subclavia izquierda. No observo alteraciones de la pleura, ni pericardio. Dos nódulos sospechosos de adenopatías paravertebrales bajas a izquierda, de hasta 15 mm.
Impresión: Adenopatías paravertebrales bajas, en el contexto son sugerentes de implante.